Tomografía computada de tórax

Hallazgos:
Tráquea y bronquios principales permeables. En el lóbulo superior derecho se observa un pequeño granuloma calcificado. Nódulo no calcificado de 5 mm en el lóbulo superior izquierdo, de aspecto tomográfico indeterminado. En ambos pulmones se observan pequeñas imágenes aéreas quísticas, compatibles con enfisema. No se observan focos de condensación ni signos de compromiso intersticial. Superficies pleurales normales. En el mediastino los grandes vasos presentan configuración y calibre conservado. Ateromatosis aórtica. Corazón de tamaño normal. No se observa linfonodos hiliares o mediastínicos aumentados de tamaño.

Impresión:
Nódulo pulmonar en el lóbulo superior izquierdo, de aspecto tomográfico indeterminado. Enfisema pulmonar. Ateromatosis aórtica.